INFORME DE TC DE TÓRAX
HALLAZGOS: Tráquea y bronquios principales permeables, con algunas secreciones mucosas. Tubo traqueal bien posicionado. Atelectasia casi completa de los lóbulos inferiores. No se observa nódulos sospechosos ni focos de condensación. Corazón de tamaño normal. No se observa derrame pericárdico. Grandes vasos mediastínicos de calibre conservado. Adenopatías cervicales inferiores izquierdas, prevascular de 10 mm y paracardíacas izquierdas de 12 mm. Cambios degenerativos de la columna dorsal. No se observa lesiones óseas infiltrativas ni destructivas. Catéteres centrales bilaterales con extremo distal en vena cava superior. Sonda enteral con extremo distal avanzado a abdomen. Nódulo calcificado tiroideo izquierdo.
IMPRESIÓN: Atelectasia de los lóbulos inferiores. Resto del estudio sin cambios significativos.